TC DE TÓRAX

HALLAZGOS:
Arbol traqueo-bronquial principal permeable. Alteración de la arquitectura pulmonar de predominio en ambos lóbulos superiores y segmentos superiores de los lóbulos inferiores, con agrupamiento de estructuras broncovasculares, retraccion cisural, y densidades micronodulares que confluyen en opacidades focales. Banda parenquimatosa cicatrizal del LSD. Grandes vasos mediastínicos de calibre y trayecto conservado. Silueta cardiaca de tamaño normal No se observa adenopatías mediastinicas ni hiliares. No se observa derrame pleural.

IMPRESIÓN:
Las alteraciones descritas son sugerentes de una enfermedad granulomatosa pulmonar. Considerar Sarcoidosis y TBC en los diagnósticos diferenciales.